Informe de TC de tórax
Hallazgos: Árbol tráqueo bronquial principal permeable. Lobectomía superior derecha. Escasas imágenes de enfisema centro lobulillar y paraseptal en el lóbulo superior izquierdo. Bandas densas de aspecto residual en ambos lobulos inferiores, asociado a bronquiectasias por tracción.. Grandes vasos mediastínicos de calibre conservado, permeables. Aorta torácica elongada , con calcificaciones parietales. Corazón aumentado de tamaño. Relación ventrículo derecho-ventrículo izquierdo mayor a 1. No identifico linfonodos mediastínicos aumentados de tamaño. Elementos de osteosíntesis dorsal bajo.